TC DE TÓRAX
HALLAZGOS: Árbol tráqueo-bronquial principal permeable. Tubo traqueal a 30 mm de la carina. Sonda enteral con extremo distal en abdomen. Han aumentado los focos de relleno alveolar, especialmente en lóbulos superiores y lóbulo inferior izquierdo. Atelectasias subsegmentarias basales. No se observa derrame pleural. Leve derrame pericárdico. Corazón de tamaño aumentado, por dilatación del VD, relación VD-VI mayor a 1. Dilatación del tronco de la arteria pulmonar, mide 31 mm de diámetro. Resto de vasos mediastínicos de calibre y trayecto normal. Catéter yugular derecho con extremo distal en aurícula derecha. No se observa linfonodos mediastínicos mayores de 10 mm. Resto sin variaciones.
IMPRESIÓN: Aumento del compromiso alveolar bilateral. Resolución del derrame pleural. Signos de hipertensión pulmonar.